TC de tórax
Descripción de hallazgos: Examen técnicamente adecuado, con buena opacificación de la arteria pulmonar y sus ramas. No se observan defectos de llene en el árbol arterial pulmonar compatibles con trombos. Grandes vasos mediastínicos sin alteraciones. Tronco de la arteria pulmonar de 25 mm de diámetro. Cámaras cardiacas de tamaño conservado, con relación VD/VI < 1. Campos pulmonares hipoinsuflados Árbol traqueo-bronquial principal permeable. Atelectasia del lóbulo medio y de los segmentos basales de ambos lóbulos inferiores. Superficies pleurales y pericardio sin alteraciones. No se observan linfonodos mediastínicos aumentados de tamaño. Esqueleto torácico sin lesiones traumáticas ni infiltrativas evidentes. Clipsquirurgicos en el lecho vesicular.
Impresión diagnóstica: Examen sin evidencias de tromboembolismo pulmonar. Atelectasia del lóbulo medio y los segmentos basales de ambos lóbulos inferiores.